TC de tórax

Hallazgos:
Se logra adecuado contraste a nivel de arteria pulmonar y ramas segmentarias. No se observan imágenes sugerentes de trombos. Arteria pulmonar principal aumentada de calibre, mide 33 mm. Resto de los grandes vasos mediastínicos de trayecto y calibre normal. Ateromatosis aortocoronaria y de vasos supraaórticos. Aumento de grosor difuso de la pared del VI, con relación VD/VI menor a 1. Calcificaciones a nivel de la válvula aórtica. Leve derrame pericárdico. Árbol tráqueo-bronquial principal permeable. Pulmones poco insuflados, sin imágenes de condensación. Áreas en mosaico de perfusión bilateral, principalmente en los lóbulos superiores y medio. Nódulos sólidos de 5 mm en el segmento basal lateral del lóbulo inferior izquierdo (imagen 208) y en el segmento anterior del lóbulo superior izquierdo (imagen 120) Atelectasia pasiva subsegmentaria basal posterior del lóbulo inferior izquierdo. Atelectasia subsegmentaria de la língula. Leve derrame pleural bilateral. No se observa linfonodos mediastínicos aumentados de tamaño. Cambios degenerativos multisegmentarios de la columna dorsolumbar y acuñamiento anterior del 12° cuerpo vertebral dorsal.

Impresión:
Examen sin evidencias de tromboembolismo pulmonar. Signos de hipertensión pulmonar. Hipertrofia ventricular izquierda y signos de valvulopatía aórtica. Ateromatosis aortocoronaria y de vasos supraórticos. Nódulos pulmonares izquierdos, inespecíficos. Leve derrame pleural bilateral y pericárdico. Acuñamiento anterior del 12° cuerpo vertebral dorsal.